Informe de TC de tórax
Hallazgos: Vía aérea principal permeable. No se observan focos de condensación, derrame pleural ni neumotórax. Pequeños nódulos sólidos pulmonares menores de 2 mm, inespecíficos. Corazón de tamaño normal. No se observa derrame pericárdico. Grandes vasos mediastínicos de calibre y trayecto normal. No se observan linfonodos aumentados de tamaño. Esqueleto torácico sin lesiones traumáticas ni destructivas evidentes. Cuerpo extraño metálico extratorácico, en relación a las partes blandas del hemitórax izquierdo a nivel del arco posterolateral de la séptima costilla y adyacente al borde posterior de la espina escapular.
Impresión diagnóstica: No se observa trauma torácico penetrante. Cuerpo extraño metálico en la pared torácica izquierda.